TC de tórax

Descripción de hallazgos:
Árbol tráqueo-bronquial principal permeable. Grandes vasos mediastínicos de trayecto y calibre normal. Pulmones bien insuflados, sin sombras de condensación. Cisura de la ácigos (variante anatómica). Nódulo pulmonar de 4 mm en el segmento anterior del lóbulo superior derecho, completamente calcificado, de aspecto benigno. No se observa derrame pleural. No se observa linfonodos mediastínicos aumentados de tamaño. Corazón de tamaño normal. Placas de ateroma mixtas aórticas. Aumento de tamaño del lobulo tiroídeo derecho e istmo , con imagen nodular hipodensa de aprox. 10 mm, que se sugiere caracterizar dirigidamente con ecotomografia.

Impresión:
Ateromatosis aortica. Bocio.